HALLAZGOS: Árbol traqueo-bronquial principal permeable. Pulmones adecuadamente insuflados, sin imágenes de condensación. Escasas áreas de enfisema centrolobulillar aislado bilateral. Pequeño nódulo calcificado en el lóbulo inferior derecho de 2 mm (imagen 134). Opacidad focal irregular de 11 mm en el segmento anterobasal del lóbulo inferior derecho, que persiste en adquisición en prono. Superficies pleurales y pericardio sin alteraciones. Corazón de tamaño normal. Grandes vasos mediastínicos de trayecto y calibre normales. Placas de ateroma calcificado en arco aórtico y coronarias. Leve dilatación de las arterias bronquiales mide hasta 3.9 mm. No se observan linfonodos mediastínicos aumentados de tamaño. Espondilosis dorsal.
IMPRESIÓN DIAGNÓSTICA: Escaso enfisema bilateral. Opacidad focal anterobasal derecha indeterminada. Leve dilatación de las arterias bronquiales. Ateromatosis aoro-coronaria.